Informe de TC de tórax
Descripción de hallazgos: Árbol traqueo-bronquial principal permeable, con algunas secreciones mucosas. Pulmón derecho disminuido de volumen, con atelectasias redondas en el lóbulo medio e inferior, sin cambios. En este control el derrame pleural ipsilateral, se observa de similar cuantía aunque se hace evidente engrosamiento y realce parietal pleural con uso de medio de contaste. Han disminuido las opacidades en vidrio esmerilado y focos de relleno alveolar bilaterales, asociado a septos interlobulillares engrosados, mayor en lóbulo superior izquierdo. Moderado derrame pleural a izquierda sin signos de encapsulamiento. Enfisema centrolobulillar en lóbulos superiores, sin cambios. Corazón aumentado de tamaño a expensas de las aurículas. Calcificaciones en el plano valvular aórtico. Pequeñas calcificaciones pericárdicas. Grandes vasos mediastínicos de trayecto y calibre normales. Ateromatosis aórtica coronaria y del origen de los troncos supraaórticos. No se observan linfonodos mediastínicos mayores de 10 mm. Esqueleto torácico sin evidencias de lesiones óseas infiltrativas. Secuelas de fracturas costales derechas.
Impresión diagnóstica: Moderado derrame pleural izquierdo y leve a derecha, este último con signos de organización. Resto del estudio sin cambios significativos.